TC de tórax
Hallazgos: Traquea y bronquios principales permeables. En el parénquima pulmonar se reconocen innumerables nódulos, espiculados de distintos tamaños, a modo de ejemplo hay un nódulo de 14.5 mm en el segmento basal medial del lóbulo inferior derecho, un nódulo de 12 mm en el segmento superior del lóbulo inferior izquierdo, y un nódulo de 14 mm en el segmento ápico-posterior del lóbulo superior izquierdo. No hay signos de linfangitis. No hay derrame pleural. La aorta y la arteria pulmonar son de calibre normal, permeables, sin evidencias de tromboembolismo. Corazón de tamaño conservado. El esófago torácico mantiene características normales. No se demostró adenopatías hiliares, ni mediastínica, sin embargo en la región cervical inferior izquierda, anterior al ángulo costo-vertebral de la primera costilla y rodeando la arteria vertebral izquierda se encontró una masa con densidad de partes blandas, de 28 mm de aspecto infiltrativa.
Impresión diagnóstica: Múltiples nódulos pulmonares y masa infiltrativa en la región cervical inferior izquierda, con aspecto de implantes secundarios.